Hallazgos: Corazón de tamaño normal. Grandes vasos mediastinicos sin alteraciones. No se observan adenopatías mediastínicas. Tráquea y bronquios principales permeables. No se observan focos de condensación pulmonar ni nódulos. Leves fenómenos atelectásicos hipoventilatorios subsegmentarios en ambas bases. Nódulo tiroideo derecho de 12 mm de diámetro mayor.
Impresión: Examen sin evidencias de diseminación intratorácica. Nódulo tiroideo derecho que se sugiere evaluar con ultrasonido.